INFORME DE TC DE TÓRAX
DESCRIPCIÓN DE HALLAZGOS: Examen técnicamente limitado por artefactos de movimiento Árbol traqueo-bronquial principal permeable. Pulmones hipo insuflados debido a severa hepatomegalia No se identifica condensación ni nódulos sospechosos en el parénquima pulmonar. No se visualiza derrame pleural, tampoco neumotórax. Corazón de tamaño normal. Leve cantidad de derrame pericárdico. Grandes vasos mediastínicos de trayecto y calibre normales. Tronco de la arteria pulmonar mide 22mm Linfoadenopatías a nivel del plano epipericárdico derecho, subcarinal y subhiliar derecho, siendo esta última la mayor, mide 3cm.Realzan con el contraste. Banda atelectásica del segmento lateral del lóbulo medio.
IMPRESIÓN: Linfoadenopatías de aspecto secundario. Leve cantidad de derrame pericárdico. Banda atelectásica en lóbulo medio.